Tomografía computada de tórax
Hallazgos: Vía aérea principal permeable. Leve aumento de extensión de las áreas de retículo intralobulillar y vidrio esmerilado, asociada a bronquiectasias y bronquielectasias por tracción, especialmente en los lóbulos superiores. No se observa panal. Persisten los signos de atrapamiento aéreo bilateral, sin variaciones. Bula subpleural en segmento posterior del lóbulo inferior derecho, sin cambios. Pequeños nódulos pulmonares se mantienen estables en tamaño y cantidad. Ha disminuido el derrame pleural bilateral, actualmente leve. Corazón aumentado de tamaño a expensas de las cámaras izquierdas. Placas ateromatosas calcificadas aórticas, de vasos supraaórticos, coronarias, valvulares aórticas y del anillo mitral. Grandes vasos mediastínicos de trayecto y calibre normales. Persisten las adenopatías paratraqueales inferiores derechos de hasta 12 mm y paracardiaco derecho de hasta 5 mm, de menor tamaño que en estudio previo. Linfonodos hiliares derechos de hasta 10 mm. Cambios degenerativos de la columna dorsal, con mayor componente esclerótico de las plataformas vertebrales de D6-D7. Esqueleto torácico sin lesiones infiltrativas.
Impresión: Leve progresión de la enfermedad pulmonar difusa con elementos de fibrosis. Signos de bronquiolitis constrictiva, en contexto de su enfermedad de base. Derrame pleural leve, menor que en examen previo. Resto sin cambios.